Informe de TC de tórax

Hallazgos:
Árbol tráqueo-bronquial principal permeable. Pulmones bien insuflados. Pequeñas áreas de enfisema en los lóbulos superiores. No se observa focos de condensación ni nódulos. No se identifica derrame pleural ni neumotórax. Grandes vasos mediastínicos de configuración y calibre normal. Linfonodos mediastínicos paratraqueales inferiores de 11 y 14 mm. Linfonodo paraaórticos de 18mm en su eje mayor. Corazón de tamaño normal sin signos de derrame pericárdico. Nódulos tiroideos hipodenso, bilaterales, de hasta 23mm. Esófago con contenido hipodenso y pared levemente engrosada.

Impresión:
Linfonodos mediastínicos aumentados de tamaño, inespecíficos. Nódulos tiroideos bilaterales. Los hallazgos en esófago son compatibles con esofagitis.